Hallazgos:
Disminución de volumen del campo pulmonar derecho, con engrosamiento pleural difuso a derecha, e imágenes densas perifericas en la base, secundarias a pleurodesis. Traquea y bronquios principales permeables. La lesión pulmonar derecha no presenta cambios. Pequeños nódulos pulmonares a izquierda, sin variaciones. No se han agregado nuevos nódulos pulmonares. Grandes vasos de configuración y calibre normal. Corazón de tamaño conservado. Linfonodos retrocrurales sin variaciones.

Impresión diagnóstica:
Control Ca pulmonar, sin variaciones.